Tomografía computada de tórax
Hallazgos: El nódulo con atenuación en vidrio esmerilado, del lóbulo superior izquierdo de 6 mm de diámetro, el nódulo mal definido de 5 mm de diámetro del segmento superior del lóbulo inferior derecho y el nódulo de 4 mm de diámetro del segmento basal posterior del lóbulo inferior izquierdo, no han variado de tamaño. No se han agregado nuevos nódulos pulmonares. Tráquea y bronquios principales permeables. El mediastino y los grandes vasos tienen configuración y calibre conservados. Como variante anatómica se observa una arteria subclavia derecha aberrante. Corazón de tamaño normal.
Impresión: Pequeños nódulos pulmonares estables en tamaño en mas de dos años .